DESCRIPCIÓN DE HALLAZGOS: Sonda enteral por asa ascendida retroesternal, con su extremo distal dirigido hacia el abdomen (ángulo de Treitz) Respecto a examen previo ha disminuido significativamente el neumomediastino y el enfisema de partes blandas, persiste leve neumomediastino anterior al arco aórtico. En la actualidad la imagen hidroaérea retrotraqueal descrita en examen previo ha disminuido significativamente de tamaño, y mide 9 x 17 mm en sus diámetros transverso y antero posterior respectivamente, presentando una pared bien definida, que realza con el medio de contraste. Árbol traqueo bronquial principal permeable. Atelectasias discoideas en ambos lóbulos inferiores. Aorta y arteria pulmonar permeables. Ha aparecido derrame pleural derecho de leve cuantía. No observo neumotórax.
IMPRESIÓN DIAGNÓSTICA: Significativa disminución de tamaño de colección hidro-aérea retrotraqueal. Disminución del enfisema de partes blandas y del neumomediastino. Sonda enteral bien posicionada. Ha aparecido leve derrame pleural derecho.